TC de tórax
Hallazgos: Tráquea y bronquios principales permeables. Disminución del diámetro coronal de la tráquea, leve estenosis en la región subglótica. No se observa focos de condensación. Atelectasias subsegmentarias en los lóbulos inferiores. Nódulo de 5 mm en segmento apical de lóbulo superior derecho (imagen 54) Nódulo pulmonar de 5 mm en el lóbulo medio (imagen 142). Otro nódulo de 4 mm en la língula (imagen 146). Moderado derrame pleural bilateral, mayor a derecha. No se observan nódulos pleurales. Cámaras cardíacas de tamaño conservado, con relación VD- VI menor a 1. Defectos de llene netos centrales en ramas pulmonares segmentarias para en lóbulo medio, segmentarias y subsegmentarias para los lóbulos inferiores, compatibles con tromboembolismo. Tronco de la arteria pulmonar mide 27 mm. Aorta de trayecto y calibre normal. Ateromatosis aórtica. No se observa linfoma mediastínicos aumento de tamaño. Linfonodos mediastínicos e hiliares izquierdos calcificados. Esqueleto torácico sin lesiones traumáticas ni destructivas. Nódulos tiroideos bilaterales, el de mayor tamaño en el lóbulo izquierdo mide 23 mm. Ausencia de contraste dilatación de la vena yugular interna y subclavia izquierda mal tronco venoso izquierdo compatible con trombosis. Subclavia y yugular derechas de pequeño calibre, permeables al igual que la vena cava superior.
Impresión: Tromboembolismo pulmonar segmentario y subsegmentario bilateral, sin signos de sobrecarga del VD. Moderado derrame pleural bilateral, mayor a derecha. Atelectasias subsegmentarias de lóbulos inferiores. Nódulos pulmonares bilaterales de naturaleza indeterminada. Ateromatosis aórtica. Nódulos tiroideos bilaterales.